INFORME DE TC DE TÓRAX
DESCRIPCIÓN DE HALLAZGOS: Focos parcheados de atenuación en vidrio esmerilado de distribución periférica, bilaterales, con mayor compromiso del lóbulo inferior izquierdo. No se observa derrame pleural. Tráquea y bronquios principales permeables. Corazón de tamaño normal. Pericardio fino. Linfonodo intrapulmonar en lóbulo inferior izquierdo de 5 mm de diámetro. No se observa linfonodos mediastínicos aumentados de tamaño. Vena cava izquierda persistente (variante anatómica).
IMPRESIÓN DIAGNÓSTICA: Hallazgos compatibles con neumonía COVID 19